Hallazgos: Árbol traqueo- bronquial principal permeable. Engrosamiento de las paredes bronquiales y áreas de impactación mucosa, asociado a bronquiectasias cilíndricas bilaterales. Patrón en mosaico pulmonar bilateral, con áreas de menor atenuación con disminución del calibre de los vasos. Densidades pleuroparenquimatosas apicales retráctiles, asociado a imágenes calcificadas endobronquiales, de aspecto secuelar. No se observa focos de condensación. Atelectasia parcial del segmento apicoposterior de lóbulo superior izquierdo y completa de la língula. Atelectasia en banda en el segmento basal anterior del lóbulo inferior derecho. Nódulos calcificados bilaterales, el mayor en lóbulo superior izquierdo, benignos. Nódulo de morfología ovalada de baja densidad que impresionan de ubicación endobronquial en el segmento medial del lóbulo medio y en la língula, el mayor de 19 mm. Leve enfisema centrolobulillar. Superficies pleurales y pericardio sin alteraciones. Corazón de tamaño normal. Ateromatosis cálcica del arco aórtico, aorta descendente y vasos supraaórticos. La aorta ascendente está elongada y presenta una pequeña dilatación sacular en su segmento distal de aproximadamente 15 mm. Tenue opacidad en vidrio esmerilado adyacente a dicha dilatación en el segmento basal posterior del lóbulo inferior izquierdo, inespecífico. No se observa adenopatías mediastínicas. Esqueleto torácico sin lesiones traumáticas ni destructivas.
Impresión diagnóstica: Bronquiectasias bilaterales y signos sugerentes de bronquiolitis constrictiva. Leve enfisema pulmonar. Cambios de aspecto secuelar pleuropulmonares en lóbulos superiores y atelectasia parcial del lóbulo superior izquierdo. Nódulos en lóbulo medio y língula, que por su morfología, pueden corresponder broncoceles. Ateromatosis cálcica aórtica y pequeño aneurisma sacular de la aorta descendente.